TC de tórax
Hallazgos: Árbol tráqueo bronquial principal permeable. Grandes vasos mediastínicos de calibre y trayecto conservado. Tronco de la arteria pulmonar mide 25 mm. Se observa un enfisema centro lobulillar de distribución difusa, bilateral, sin cambios con respecto al examen previo. Se observan imágenes de condensación. Persiste banda atelectásica que compromete el lóbulo medio, de aspecto cicatricial. Persiste nódulo sólido de 5 mm en el segmento posterior del lóbulo superior derecho, de 3 mm en el segmento anterior del lóbulo superior izquierdo, y un nódulo calcificado de 2 mm en el segmento basal lateral del lóbulo inferior izquierdo. Sin cambios significativos en sus características tomográficas con respecto al examen previo. No se observa derrame pleural. No se identifican linfonodos mediastínicos aumentados de tamaño. Corazón de tamaño conservado. No se observa derrame pericárdico.
Impresión diagnóstica: Nódulos sólidos pulmonares sin cambios. Atelectasia cicatricial del lóbulo medio. Enfisema pulmonar centro lobulillar bilateral.